INFORME DE TC DE TÓRAX

DESCRIPCIÓN DE HALLAZGOS:
Árbol traqueo-bronquial principal permeable. Traqueocele posterolateral derecho pequeño. Engrosamiento de las paredes bronquiales principales y a nivel segmentario con áreas de impactación mucosa principalmente en el lóbulo medio, língula y hacia las bases pulmonares. Leve dilatación bronquial en el lóbulo medio. Opacidades lineales, en vidrio esmerilado y escaso relleno alveolar de predominio peribroncovascular, más destacado en los lóbulos superiores, de distribución parcheada. Atelectasias subsegmetarias en língula y lóbulo medio y basales. Nódulo solido de 6 mm en el LM (imagen 202), nódulo en vidrio esmerilado de 4 mm en la base izquierda (imagen 223), otros nódulos menores de 4 mm. Superficies pleurales y pericardio sin alteraciones. Corazón de tamaño normal. Esclerosis cálcica valvular aórtica. Grandes vasos mediastínicos de trayecto y calibre normales. No se observan linfonodos mediastínicos aumentados de tamaño. Esqueleto torácico sin lesiones infiltrativas evidentes.

IMPRESIÓN:
Los hallazgos descritos impresionan en el contexto de un compromiso infeccioso de la vía aérea. El patrón es no específico, sin embargo se sugiere descartar en el diagnóstico una infección por Aspergillus. Nódulos pulmonares pequeños